TOMOGRAFÍA COMPUTADA DE TÓRAX

DESCRIPCIÓN DE HALLAZGOS:
Tráquea y bronquios principales permeables. En el parénquima pulmonar no se observan focos de condensación, hay un tenue patrón reticular fino en la región cortical de los lóbulos inferiores y superior izquierdo, inespecífico, no hay signos de panalización ni bronquiectasias. Opacidad plana de 5 mm a nivel del lóbulo medio, plano cisural menor, de aspecto benigno. Nódulo calcificado compatible con un granuloma a nivel de la língula. No observo derrame pleural. No observo adenopatías mediastínicas. El corazón es de tamaño normal. Aorta torácica de calibre normal. Arteria pulmonar sin alteraciones tomográficas. Stent en área de proyección de arteria descendente anterior.

IMPRESIÓN:
Pequeño nódulo pulmonar aplanado en plano cisural derecho, de aspecto benigno. No observo otros hallazgos significativos.